TC de tórax
Hallazgos: Vía aérea principal permeable. No se observa focos de condensación ni nódulos pulmonares de carácter sospechoso. Bandas atelectásicas en el segmento basal anteromedial del lóbulo inferior izquierdo y en la língula. Aisladas bronquiolectasias y densidades lineales en la periferia del segmento basal lateral del lóbulo inferior derecho. No se observa derrame pleural. Dilatación del tronco arterial pulmonar, mide 32,5 mm. Corazón de tamaño normal. Leve derrame pericárdico. No se observaron adenopatías. Leve dilatación del esófago torácico, con contenido líquido. Sin lesiones óseas de carácter destructivo.
Impresión diagnóstica: Mínimos cambios fibróticos pulmonares basales derechos. Dilatación de la arteria pulmonar. Leve derrame pericárdico. Dilatación esofágica.